Tomografía computada de tórax

Hallazgos:
Arbol tráqueo bronquial principal permeable. Pulmones sin imágenes de condensación. Actualmente se observa una opacidad nodular alargada asociada a bronquiectasias y bronquiolectasias focales en el segmento basal posterior de lóbulo inferior izquierdo que actualmente mide 15 x 5 mm (imagen 106) y que previamente correspondía a un nódulo sólido espiculado de 20 x 16 mm. Nódulo descrito previamente en el segmento apicoposterior del lóbulo superior izquierdo actualmente de similar tamaño, mide 4 mm. Superficies pleurales y pericardio sin alteraciones. Corazón de tamaño normal. Grandes vasos mediastínicos de trayecto y calibre normales. Como variante anatómica hipoplasia de arteria vertebral derecha, y descrito. No se observan linfonodos mediastínicos aumentados de tamaño. Esqueleto torácico sin lesiones destructivas.

Impresión diagnóstica:
Significativa disminución de tamaño del nódulo pulmonar del LII. Pequeño nódulo pulmonar en lóbulo superior izquierdo sin cambios.